INFORME DE TC DE TÓRAX

DESCRIPCIÓN DE HALLAZGOS:
Árbol traqueo-bronquial principal permeable. Engrosamiento septal liso difuso y del intersticio axial. No se observa imágenes de condensación ni nódulos sospechosos. Imagen quistica de 7 mm en el segmento basal lateral del lóbulo inferior izquierdo. Atelectasias bibasales. Moderado derrame pleural bilateral. Derrame pericárdico laminar. Corazón de tamaño normal. Calcificaciones coronarias. Grandes vasos mediastínicos de trayecto y calibre normales, permeables. Ateromatosis cálcica aórtica y de vasos supraaórticos. Linfonodos mediastínicos de tamaño normal. Linfonodos hiliares izquierdos aumentados de tamaño hasta 15 mm. Foco esclerótico en la cabeza humeral derecha que puede corresponder a enostosis. No se observa lesiones óseas destructivas.

IMPRESIÓN:
Signos de edema pulmonar. Moderado derrame pleural bilateral y leve derrame pericárdico. Linfonodos hiliares izquierdos aumentados de tamaño. Ateromatosis aorto-coronaria y de vasos supra aórticos.